TC de tórax
Descripción de hallazgos: Vía aérea principal permeable. Ascenso del hemidiafragma izquierdo. No se observan focos de condensación. Múltiples nódulos pulmonares bilaterales sólidos, de distintos tamaños, de distribución al azar, el mayor de 11 mm en el segmento basal posterior del lóbulo inferior derecho. No se observa derrame pleural. Grandes vasos mediastínicos de calibre conservado. Corazón de tamaño normal. Linfonodos mediastínicos de tamaño normal. Nódulo heterogéneo tiroideo izquierdo de 20 mm. Fractura antigua del 11° arco costal posterior derecho.
Impresión: Nódulos pulmonares bilaterales compatibles con implantes secundarios. Nódulo tiroideo izquierdo.